TC de tórax

Descripción de hallazgos:
Árbol traqueo bronquial principal permeable, con secreciones traqueales. Atelectasias subsegmentarias en lobuelo medio y língula. No se observan imágenes de condensación ni nódulos mayores de 3 mm. Superficie pleural y perdicardio sin alteraciones. Corazón de tamaño normal. Vasos mediastínicos de trayecto y calibre normales. Placas de ateroma calcificadas en arterias coronarias. El tronco de la arteria pulmonar mide 21 mm. Adenopatías periaórticas, a derecha de 5 mm (imagen 110), que previamente medía 8 mm y a izquierda de 8 mm (imagen 141), que medía 11 mm y yugular izquierda de 8 mm en su diámetro menor (imagen 13). Esqueleto torácico sin lesiones. Pequeña imagen nodular tiroidea izquierda de 9 mm. Pequeñas hernias diafragmáticas posteriores con contenido adiposo.

Impresión diagnóstica:
Disminución de tamaño de adenopatías mediastínicas y estabilidad de tamaño de la adenopatías yugular izquierda. Resto del examen no presenta cambios significativos para consignar.